Informe de TC de tórax
Hallazgos: Árbol tráqueo-bronquial principal permeable. Vasos mediastínicos de trayecto y calibre normales. Pulmones sin imágenes de condensación ni nódulos mayores de 5 mm. No se observa derrame pleural. No se observa linfonodos aumentados de tamaño. Corazón de tamaño normal. Esqueleto torácico sin lesiones infiltrativas. Pectus excavatum, que determina compresión y deformidad del VD, con un índice de Haller de 4,9, medido a nivel de la apófisis xifoides distal. Tilt esternal de aproximadamente 26° hacia la derecha.
Impresión: Examen sin hallazgos de diseminación secundaria. Pectus excavatum.